INFORME DE TC DE TÓRAX

HALLAZGOS:
Árbol traqueo-bronquial principal permeable. Pulmones bien insuflados, sin imágenes de condensación. Nódulo de 5 mm en segmento anterior del lóbulo superior derecho (imagen 91) y de 2 mm en el segmento basal lateral del lóbulo inferior izquierdo (imagen 155), sin cambios respecto a examen previo. No se observan nuevos nódulos. No se observa derrame pleural. Grandes vasos mediastínicos de trayecto y calibre normales. Corazón de tamaño normal. No se observa derrame pericárdico. No se observan linfonodos mediastínicos aumentados de tamaño. Esófago dilatado, sin cambios respecto a examen previo.

IMPRESIÓN:
Nódulos pulmonares de naturaleza indeterminada, estables respecto a control previo.